Informe de TC de tórax

Antecedentes:
Control, tumor maligno de vaina de Schwann en operado en mediastino posterior.

Descripción de hallazgos:
Vía aérea principal permeable. No se observa focos de condensación. Opacidades parenquimatosas en banda, asociadas a leve dilatación bronquiolar en la región medial del pulmón izquierdo, posiblemente residuales postquirúrgicas. Tenues opacidades vidrio esmerilado en la periferia del segmento basal lateral del lóbulo inferior izquierdo. No se observa derrame pleural. Clips metálicos paravertebrales izquierdos. Grandes vasos mediastínicos de calibre normal. Corazón de tamaño conservado, no se observa derrame pericárdico. No se identifica adenopatías. Esqueleto torácico sin lesiones infiltrativas o traumáticas.

Impresión:
Tenues opacidades en vidrio esmerilado en el lóbulo inferior izquierdo, que puede ser de origen inflamatorio.